TC de tórax

Descripción de hallazgos:
Traquea y bronquios principales permeables. Imagen partes blandas de aspecto infiltrativo en la región hiliar derecha de bordes mal definidos que rodea las estructuras broncovasculares y se extiende al mediastino Se asocia a amputación de bronquio para el segmento anterior del lóbulo superior derecho y oclusión parcial para el lóbulo medio con atelectasia del lóbulo medio e inferior derecho y parte del lóbulo superior. Múltiples nódulos pulmonares bilaterales, de diferentes tamaños, compatibles con metástasis. Engrosamiento septal difuso del pulmón derecho, compatible con linfangitis carcinomatosa. Derrame pleural derecho de moderada cuantía con nódulos pleurales de hasta 15 mm de diámetro compatible con compromiso neoplásico secundario. Adenopatías cervicales, paratraqueales superiores e inferiores, paraaorticas, prevasculares, subaorticas y subcarinales, que miden hasta 22 mm. Grandes vasos mediastínicos de trayecto conservado. Aorta ascendente mide 32mm y la descendente mide 25mm. Moderada dilatación del tronco de la arteria pulmonar, que mide 40 mm. Amputación de la arteria para el lóbulo superior derecho e importante estenosis de la vena pulmonar para este lóbulo. Corazón de aumentado de tamaño. Calcificación parietal del arco aórtico, de la válvula aortica y arterias coronarias. Adenopatías abdominales aortocavas que miden hasta 14mm. Tiroides aumentada de tamaño, de aspecto multinodular.

Impresión:
Lesión infiltrativa de aspecto neoplásico en la región hiliar derecha asociado a atelectasia lobulo medio e inferior derecho y parte del lóbulo superior. Linfangitis carcinomatosa. Múltiples nódulos pulmonares bilaterales compatibles con implantes secundarios. Adenopatías hiliares y mediastínicas ipsi y contralaterales. Adenopatías cervicales. Derrame pleural derecho de aspecto neoplásico. Dilatación del tronco de la arteria pulmonar, sugerente de hipertension pulmonar.